Tomografía computada de tórax
Hallazgos: Árbol tráqueo-bronquial principal permeable. Grandes vasos mediastínicos de trayecto y calibre normal. Remanente de tejido timico en mediastino anterior, algo mayor de lo esperado para la edad del paciente. No se observa masa mediastínica. Pulmones bien insuflados, sin sombras de condensación ni nódulos. Atelectasias subsegmentarias en lobulo medio y lingula. No se observa derrame pleural. No se observa linfonodos mediastínicos aumentados de tamaño. Corazón de tamaño normal.
Impresión diagnóstica: Remanente de tejido tímico en mediastino anterior ¿hiperplasia tímica?